Hallazgos:
Árbol tráqueo-bronquial principal permeable. Grandes vasos mediastínicos de trayecto y calibre normal. Pequeñas placas calcificadas en las paredes del arco aortico. Nódulos paracisurales de 5, 4y 3 mm en el lobulo medio. Nódulo paracisural de 3 mm en el segmento superior del lobulo inferior derecho. Nódulos periféricos de 2 y 4 mm en el segmento basal lateral del lobulo inferior derecho. Dos nódulos de 5 mm en el segmento basal lateral del lobulo inferior izquierdo. Dos nódulos de 5 y 4,5 mm en el segmento basal anteromedial del lobulo inferior izquierdo. Dos nodulos de 3 y 4 mm en el segmento apicoposterior del lobulo superior izquierdo. Pequeño nódulo calcificado en el segmento lingular superior de aspecto benigno. No se observa derrame pleural. No se observa linfonodos mediastínicos aumentados de tamaño. Corazón de tamaño normal.

Impresión:
Pequeños nódulos pulmonares de naturaleza indeterminada. Aquellos paracisurales posiblemente corresponden a linfonodos intrapulmonares.